Tomografía computada de tórax

Descripción de hallazgos:
Árbol traqueo-bronquial principal permeable, leve engrosamiento de la pared bronquial. Leve engrosamiento septal liso pulmonar bilateral, de predominio en ambas bases pulmonares, asociado a áreas de vidrio esmerilado bibasales y leve-moderado derrame pleural bilateral. Condensaciónes - atelectasias parciales de ambos lóbulos pulmonares inferiores. No se observan nódulos sospechosos. Corazón de tamaño aumentado. Válvula protésica aórtica. Calcificaciones coronarias. Pericardio sin alteraciones. Grandes vasos mediastínicos de trayecto y calibre normales. Placas ateromatosas calcificadas en aorta ascendente, arco aórtico, aorta descendente y abdominal, y en ramas supra-aórticas. No se observan linfonodos mediastínicos aumentados de tamaño. Esqueleto torácico sin lesiones traumáticas evidentes. Hernia hiatal. Bocio. Monorreno derecho.

Impresión diagnóstica:
Signos de edema pulmonar asociado a derrame pleural bilateral. Condensaciones - atelectasias parciales bibasales. Aumento del tamaño cardíaco. Ateromatosis aortocoronaria. Hernia hiatal. Bocio.